TC de tórax

Hallazgos:
Examen con artefacto de movimiento. Árbol traqueo-bronquial principal permeable. Atelectasias bibasales subsegmentarias. No se identifica imágenes de condensación ni nódulos mayores de 6 mm. Considerable menor magnitud del vidrio esmerilado parcheado bilateral, perihiliar y periférico, con predominio en el lóbulo medio, descrito en examen previo. Persiste sin cambios significativos el mínimo engrosamiento septal en lóbulos superiores. Regresión completa del derrame pleural izquierdo, persistiendo de escasa cuantía a derecha. Corazón de tamaño normal. Calcificaciones parietales aortocoronarias y en el anillo mitral. Pericardio sin alteraciones Grandes vasos mediastínicos de trayecto y calibre normales. No se observan linfonodos mediastínicos aumentados de tamaño. Esqueleto torácico sin lesiones traumáticas ni infiltrativas evidentes. Se ha retirado catéter venoso central subclavio izquierdo.

Impresión diagnóstica:
Regresión de la magnitud del vidrio esmerilado bilateral, hallazgo inespecífico. Mínimo derrame pleural derecho. Ateromatosis aortocoronaria.